Informe de TC de tórax
Descripción de hallazgos: Árbol tráqueo-bronquial principal permeable. Tubo endotraqueal con su extremo distal a 3 cm de la carina, su extremo distal se observa apoyado sobre la cara lateral derecha de la traquea. Grandes vasos mediastínicos de trayecto y calibre normal. Tronco de arteria pulmonar de calibre normal, mide 27mm. Opacidades centrales en vidrio esmerilado, actualmente asociadas a focos de condensación con broncograma aéreo de los segmentos posteriores de ambos lóbulos inferiores. No se observa derrame pleural. No se observa linfonodos mediastínicos aumentados de tamaño. Corazón de tamaño normal. Leve derrame pericárdico. Vía venosa central con su extremo distal en vena cava superior. Sonda naso gástrica, con su extremo distal en estomago.
Impresión diagnóstica: Focos de condensación bilaterales y áreas den vidrio esmerilado, posiblemente en el contexto de un cuadro infeccioso o aspiración. Leve derrame pericárdico.